Informe de TC de tórax
Hallazgos: Vía aérea principal permeable. Bronquiectasias cilíndricas y varicosas bilaterales. Patrón reticular y vidrio esmerilado de distribución predominante peribroncovascular y en menor cuantía subpleural, asociado a bronquiectasias y bronquiolectasias por tracción, con mayor compromiso de las bases pulmonares. No observo panalización. También se identifican pequeños focos de condensación periféricos, de predominio en lóbulos superiores. Algunas osificaciones puntiformes basales bilaterales. No se observa derrame pleural ni pericárdico. Corazón de tamaño normal. Calcificaciones en el plano valvular aórtico y en arterias coronarias. Grandes vasos mediastínicos de trayecto y calibre normal. Placas calcificadas de la aorta y en vasos supraaórticos. No se observan linfonodos mediastínicos aumentados de tamaño. Esqueleto torácico sin lesiones destructivas evidentes.
Impresión: Enfermedad pulmonar intersticial difusa, con patrón de neumonía de neumonía intersticial no específica (NSIP) de tipo fibrosante. Las imágenes de condensación periféricas son sugerentes de pequeños focos de neumonía organizada (OP). Ateromatosis aortocoronaria y de vasos supraaórticos.